TOMOGRAFÍA COMPUTADA DE TÓRAX

DESCRIPCIÓN DE HALLAZGOS:
Tráquea y bronquios principales permeables. Tenues opacidades subpleurales en ambas bases pulmonares por hipoventilación, con foco de mayor tamaño en el lobulo inferior izquierdo que puediera correspondera foco neumonico. Derrame pleural leve a izquierda. Enfisema centrolobulillar de predominio en lóbulos superiores. Corazón de tamaño normal. Grandes vasos mediastinicos de trayecto y calibre habituales. No se observan linfonodos mediastínicos ni hiliares aumentados de tamaño. Dilatación esofágica con presencia de contenido liquido en su interior.

IMPRESIÓN:
Foco de condensación basal izquierdo. Leve derrame pleural izquierdo. Enfisema centrolobulillar. Dilatación del esófago intratorácico, sin una causa evidente por este método de estudio.